Informe de TC de tórax

Descripción de hallazgos:
Vía aérea principal permeable. No se observa focos de condensación. Nódulo de 4 mm en el segmento basal lateral del lóbulo inferior izquierdo (imagen 203). Nódulo completamente calcificado en el segmento basal posterior lóbulo inferior izquierdo, benigno. No se observa derrame pleural. Superficie pleural lisa. Grandes vasos mediastínicos permeables y de calibre conservado, con placas de ateroma escasas parcialmente calcificadas en aorta descendente. Corazón de tamaño conservado. Calcificaciones coronarias y signos de revascularización miocárdica. No se observa derrame pericárdico. No se observa adenopatías mediastínicas. Esqueleto torácico sin lesiones infiltrativas. Alambres de esternotomía.

Impresión:
Pequeño nódulo pulmonar del lóbulo inferior izquierdo de naturaleza indeterminada. Ateromatosis aortocoronaria.